Tomografía computada de tórax

Hallazgos:
Tráquea y bronquios de calibre normal, permeables. No se han agregado lesiones nodulares pulmonares ni áreas de condensación. No hay evidencias de derrame pleural. Corazón de tamaño normal. Arteria pulmonar de calibre conservado. Aorta de calibre y trayecto normales, con placas de ateroma parcialmente calcificada en las paredes y una hipodensa levemente irregular de 5 mm en el cayado , inmediatamente distal a la emergencia de subclavia izquierda, sin cambios. Placa ateroma calcificada en origen de subclavia izquierda que no determina estenosis significativa. No se han agregado adenopatías en mediastino. Tiroides pequeña, heterogénea, con nódulos hipodensos de hasta 7 mm, sin variación. No se identifica lesiones óseas destructivas.

Impresión diagnóstica:
Examen sin evidencias de diseminación al tórax. Ateromatosis aórtica. Nódulos tiroideos.